TC de tórax
Hallazgos: Árbol traqueo bronquial principal permeable. Pulmones adecuadamente insuflados. No se observa focos de condensación. Enfisema paraseptal apical bilateral. Pequeños nódulos pulmonares de hasta 3 mm en el lóbulo superior derecho, sin cambios respecto a estudio previo; no se observa nuevos nódulos. Superficies pleurales y pericárdica sin alteraciones. Corazón de tamaño normal. Grandes vasos mediastínicos de calibre y trayecto conservado. Reservorio de quimioterapia en la pared torácica derecha con catéter venoso central con su extremo distal en vena braquiocefálica izquierda. No se observa linfonodos mediastínicos mayores de 10 mm de diámetro menor. No se observa lesiones traumáticas ni destructivas en el esqueleto torácico.
Impresión diagnóstica: Pequeños nódulos pulmonares derechos, estables. Enfisema pulmonar.